Hallazgos: Vía aérea central permeable. Engrosamiento las paredes bronquiales de predominio en lóbulo superior derecho. No se observan focos de condensación. Atelectasia parciales del lóbulo inferior derecho, segmentos basales izquierdos y segmento posterior del lóbulo superior derecho . Bandas atelectásicas subsegmentarias en el resto de los lóbulos. Nódulos sólidos poligonales de hasta 5 mm mm en segmento anterior del lóbulo superior derecho (imagen 97) y pericisural derecho de paréntesis imagen 115), con características de linfonodos intrapulmonares. Nódulos peribroncovasculares en el segmento apical del lóbulo superior derecho (imágenes 80 y 85). Derrame pleural bilateral, de leve cuantía a derecha y laminar a izquierda, de densidad líquida. Corazón de tamaño normal, sin derrame pericárdico. Grandes vasos mediastínicos de trayecto y calibre normales. Catéter venoso central de inserción periférica con extremo distal en vena cava superior. No se observan adenopatías mediastínicas ni axilares. Esqueleto óseo torácico visibles sin lesiones de aspecto agresivo. Pequeña colección hidroaérea subhepática parcialmente visualizada con extremo de un tubo de drenaje que impresiona sin variaciones.
Impresión: Derrame pleural bilateral de leve cuantía a derecha y laminar a izquierda. Atelectasia pasiva parcial del lóbulo inferior derecho y subsegmentarias bilaterales.